TC de tórax

Hallazgos:
Contraste adecuado de la arteria pulmonar y sus ramas. Tronco de la arteria pulmonar de calibre normal. No se observa defectos de llene sugerentes de trombo. Cámaras cardiacas de tamaño normal. Relación ventrículo derecho- ventrículo izquierdo menor a uno. Extensos focos de condensación pulmonar y áreas de vidrio esmerilado comprometiendo ambos lóbulos superiores, lóbulo inferior izquierdo, segmento superior del lóbulo inferior derecho y lóbulo medio. El árbol traqueobronquial principal se observa permeable. No se observa linfonodos mediastínicos aumentados de tamaño.

Impresión:
Examen negativo para tromboembolismo pulmonar. Enfermedad pulmonar multifocal compatible con neumonía.